Informe de TC de tórax

Hallazgos:
Se evidencia una lesión peribroncovascular de aspecto pseudonodular adyacente al bronquio del segmento lateral del lóbulo medio, con una extensión de 28 mm y aspecto ramificado, con calcificaciones parciales. No se evidencia adenopatías mediastínicas. Grandes vasos mediastínicos de calibre y trayecto conservado, observándose una pequeña placa de ateroma calcificado a nivel aórtico. Cámaras cardíacas de tamaño normal. No se evidencia neumotórax ni derrame pleural. En forma incidental, se evidencia cálculos a nivel de la vesícula, el de mayor tamaño de 35 mm.

Impresión:
La lesión visible en el lóbulo medio puede corresponder a secuelas de una lesión granulomatosa con ocupación y dilatación bronquial. Colelitiasis